Informe de TC de tórax

Descripción de hallazgos:
Árbol traqueo-bronquial principal permeable. Mucosidad en el tercio inferior de la pared traqueal inferolateral derecha. Pulmones normalmente insuflados. Áreas de condensaciones confluentes en los segmentos apical y posterior del LSD, aspecto posterior del lóbulo medio y segmentos posteriores de ambos lóbulos inferiores, mayor a derecha, asociada a algunas opacidades parcheadas en vidrio esmerilado peribroncovasculares en el LSI y en el segmento anterior del LSD. Superficies pleurales y pericardio sin alteraciones. Corazón de tamaño normal. Stent en coronaria derecha. Grandes vasos mediastínicos de trayecto y calibre normales. No se observan linfonodos mediastínicos aumentados de tamaño. Esqueleto torácico sin lesiones.

Impresión:
Hallazgos compatibles con neumonía multifocal bilateral de predominio en el pulmón derecho. Stent en coronaria derecha.